Informe de TC de tórax
Descripción de hallazgos: Examen con adecuada opacificación de la arteria pulmonar y sus ramas, sin identificarse defectos de llene compatibles con trombos. Tronco de la arteria pulmonar de calibre normal, mide 25 mm. Aorta y vasos arteriales supraaórticos permeables y de calibre normal. Ateromatosis aórtica. Corazón de tamaño normal, con relación VD/VI cercana a 1. No se observa derrame pleural ni pericárdico. Adenopatía hiliar derecha de 10 mm. Disminución de calibre de la tráquea subglótica, sin masas adyacentes. Tráquea distal y bronquios principales permeables. Finas bandas atelectásicas basales bilaterales. Opacidades nodulares centrolobulillares, algunas con morfología de “árbol en brote”, en los lóbulos inferiores, predominantemente en el segmento basal anterior derecho. Nódulo sólido de 4 mm en el segmento superior del lóbulo inferior izquierdo (imagen 128) y dos nódulos sólidos de 6 mm en los segmentos basales laterales de cada lóbulo inferior (imágenes 183 y 213). No se identifican lesiones óseas de aspecto agresivo. Discreta disminución de altura del cuerpo vertebral C6. Clips en el lecho vesicular. Divertículos colónicos no complicados.
Impresión diagnóstica: Examen sin evidencia de tromboembolismo pulmonar. Signos sugerentes de estenosis traqueal subglótica. Bronquiolitis infecciosa en los lóbulos inferiores. Pequeños nódulos en los lóbulos inferiores, inespecíficos. Adenopatía hiliar derecha. Ateromatosis aórtica. Divertículos colónicos no complicados.